TOMOGRAFÍA COMPUTADA DE TÓRAX
DESCRIPCIÓN DE HALLAZGOS: Vía aérea principal permeable. No se observa focos de condensación ni nódulos pulmonares de morfología sospechosa. Nódulos calcificados bilaterales, el mayor basal derecho, benignos. Atelectasias en banda periférica en los lóbulos inferiores. No se observa derrame pleural ni nódulos pleurales. Grandes vasos mediastínicos permeables y de calibre normal. Placas de ateroma parcialmente calcificadas parietales aórticas. Corazón de tamaño normal. Calcificación de arterias coronarias. No se observa derrame pericárdico. Glándula tiroides aumentada de tamaño, con nódulos heterogéneos bilaterales, los mayores a derecha de aproximadamente 24 mm. No se observa adenopatías. No se observa lesiones óseas destructivas.
IMPRESIÓN DIAGNÓSTICA: Atelectasias bibasales. Bocio nodular. Ateromatosis aortocoronaria.